Informe de TC de tórax

Hallazgos:
Árbol traqueo-bronquial principal permeable. Escasas secreciones en la tráquea. No se observa focos de condensación ni nódulos mayores de 5 mm. Contornos pleurales y mediastínicos conservados. Corazón de tamaño normal. Leve dilatación de la aorta ascendente, mide 41 mm. Arteria pulmonar de calibre conservado. No se observa linfonodos mediastínicos mayores a 10 mm de diámetro. Esqueleto torácico sin lesiones agresivas evidentes.

Impresión:
Leve dilatación de aorta ascendente.